Descripción de hallazgos: Vía aérea principal permeable. Moderado derrame pleural bilateral. Atelectasia parcial de los lóbulos inferiores. Leve engrosamiento septal pulmonar bilateral y del intersticio axial. No se observa neumotórax. Grandes vasos mediastínicos de calibre conservado, con placa de ateroma parietales calcificadas aórticas y en troncos supra aórticos. Dilatación aneurismática de la región apical del ventrículo izquierdo, la que además presenta una imagen lineal sub endocárdica hipodensa. Extensas calcificaciones en arterias coronarias y en plano valvular aórtico. No se observa derrame pericárdico. Linfonodos mediastínicos paratraqueales superiores derechos de hasta 10 mm. Glándula tiroides difusamente aumentada de tamaño. Aparente solución de continuidad en la pared lateral derecha del esófago cervical, de aproximadamente 7 mm. a nivel del cartílago cricoides, asociada a una colección cervical lateral derecha hipodensa con burbujas de gas de aproximadamente 66 x 23 mm que se insinúa en mediastino superior y que se extiende hasta los planos superficiales, alcanzando el plano cutáneo en la región cervical inferior. Pequeño tubo de drenaje cervical derecho, con extremo anterior a la desembocadura de la vena braquiocefálica izquierda. Sonda enteral con extremo infradiafragmático. Leve cantidad gas en los planos blandos de la región cervical. Alteración de la estructura del esqueléto torácico, con algunas imágenes erosivas articulares y calcificaciones en tejidos blandos, compatibles con el diagnóstico de referencia.
Impresión diagnóstica: Signos de perforación de esófago cervical asociada a colección cervical inferior derecha. Cambios de aspecto inflamatorio y enfisema de las partes blandas cervicales según lo descrito. Moderado derrame pleural bilateral y atelectasia parcial de los lóbulos inferiores. Extensa ateromatosis cálcica aórtica, de tronco supra aórticos y arterias coronarias. Secuelas de infarto antero apical del ventrículo izquierdo con dilatación aneurismática.